INFORME DE TC DE TÓRAX
DESCRIPCIÓN DE HALLAZGOS: Vía aérea principal permeable. Densidades irregulares en los vértices de ambos pulmones, de aspecto residual. Pequeño foco de condensación periférico en el segmento posterior del lóbulo superior derecho. No se observa derrame pleural ni neumotórax. Aorta de calibre conservado, sin imágenes parietales espontáneamente densas ni flap de disección, permeable y con algunas placas de ateromas parietales parcialmente calcificadas. Tronco de la arteria pulmonar de calibre normal, no hay imagen de trombo central ni periferico. No se observa linfonodos hiliares ni mediastínicos mayores a 10 mm. Corazón de tamaño conservado.
IMPRESIÓN: Sin evidencia de TEP actual. Pequeño foco de condensación del lóbulo superior derecho. Ateromatosis cálcica aórtica.